TC de tórax

Descripción de hallazgos:
Tráquea, vía aérea central permeables. En ambos lóbulos superiores, persiste opacidades nodulares, que en este control miden 25 mm la derecha, y 44 mm la izquierda, presentando zonas de cavitación central. Asimismo persisten las opacidades nodulares en lóbulo inferior derecho, y segmento medial del lóbulo medio, las que también se han cavitado. Existe un mayor grado de insuflación de lóbulos inferiores con disminución de la fenómenos atelectásicos que eran visibles en estudio previo. Escaso derrame pleural izquierdo. Dilatación del tronco de arteria pulmonar de 38 mm. Calcificación severa de arterias coronarias. No observo derrame pericárdico. Vía venosa central yugular izquierda con extremo distal en tronco venoso izquierdo.

Impresión:
Control de aspergilosis invasiva, que muestra que las lesiones pulmonares nodulares se han cavitado, y que no han aparecido nuevas lesiones. Ateromatosis coronaria, signos de hipertensión pulmonar.